INFORME DE TC DE TÓRAX
DESCRIPCIÓN DE HALLAZGOS: Examen técnicamente adecuado, con buena opacificación de la arteria pulmonar y sus ramas. No se observan defectos de llene en el árbol arterial pulmonar compatibles con trombos. Tronco de la arteria pulmonar de 29 mm de diámetro. Cámaras cardiacas de tamaño conservado, con relación VD/VI < 1. Grandes vasos mediastínicos sin alteraciones. Adenopatías paratraqueal inferior derecha e izquierda, la más grande de 13 mm, sin cambios. No se identifica derrame pleural. Pericardio sin alteraciones. Árbol tráqueo-bronquial principal permeable. Las condensaciones pulmonares bilaterales, parcheadas y de predominio los lóbulos inferiores, asociados a algunas bandas parenquimatosas y atelectasias en ambos lóbulo inferiores, de similar extensión y densidad respecto estudio previo. No se observan nódulos pulmonares mayores de 5 mm de diámetro. Esqueleto torácico sin lesiones traumáticas ni destructivas evidentes. La porción visible del abdomen destaca esteatosis hepática difusa.
IMPRESIÓN: Examen sin evidencias de tromboembolismo pulmonar. Neumonía multifocal con condensaciones pulmonares bilaterales y parcheadas, sin cambios respecto a previo y con patrón altamente sugerentes de CoVID- 19. Adenopatías paratraqueal derecha e izquierda, sin cambios. Esteatosis hepática difusa.